Hallazgos:
Árbol traqueo-bronquial principal permeable. Cambios cicatriciales en segmento apicoposterior del lóbulo izquierdo y para cisurales izquierdos. Atelectasias subsegmentarias en segmento medial del lóbulo medio, ambos segmentos lingulares, y basal posterior derecho. No se identifican focos de condensación, derrame pleural ni neumotórax. El nódulo sólido sólido de segmento superior del LID conocido, actualmente es de mayor tamaño mide 7 mm (imagen 144) Ha aparecido un nódulo sólido en el segmento anterior del lóbulo inferior derecho, de bordes lobulados. El cual mide 15 mm de diámetro mayor. Pericardio sin alteraciones. Linfonodo pleural adyacente a segmento apical del LSD. Corazón de tamaño normal. Grandes vasos mediastínicos de trayecto y calibre normales. No se observan linfonodos mediastínicos aumentados de tamaño. Linfonodo axilar izquierdo calcificado. Reservorio de quimioterapia en pared torácica anterior derecha con extremo distal insinuado en aurícula derecha. Espondilosis dorsal.

Impresión:
Nódulos pulmonares derechos de aspecto sospechoso, el mayor impresiona corresponder a un implante secundario. Cambios cicatriciales de metastasectomía izquierda. Atelectasia subsegmentarias bilaterales.